Informe de TC de tórax
Hallazgos: Vía aérea principal permeable. Bronquiolectasias por tracción asociadas a retículo subpleural, predominando en regiones apicales y posteriores de lóbulos inferiores. Esto se acompaña de opacidades en vidrio esmerilado parcheado, de distribución peribroncovascular, con predominio en lóbulos superiores y lóbulo inferior izquierdo, asociado ver algunas bronquiolectasias por tracción. No se observa panalización. Pequeño nódulo calcificado de 2 mm (imagen 117) en segmento medial del LM, benigno. Nódulo subpleural de 4 mm (imagen 158) en segmento anteromedial del LII, compatible con linfonodo intrapulmonar. No se observa nódulos sospechosos. Superficies pleurales y pericardio sin alteraciones. Corazón de tamaño normal. Grandes vasos mediastínicos de trayecto y calibre normal. Placas cálcicas en cayado aórtico. Linfonodo paratraqueal inferior derecho e hiliares bilaterales de hasta 12 mm. Esqueleto torácico sin lesiones traumáticas ni infiltrativas evidentes.
Impresión: Enfermedad pulmonar difusa fibrosante no UIP, posiblemente en relación con enfermedad de base (AR). Adenopatías hiliares y mediastínica derecha. Ateromatosis aórtica.